Informe de TC de tórax
Hallazgos: Árbol traqueo bronquial principal permeable. Opacidad focal nodular sólida periférica de bordes mal definidos en segmento superior del lóbulo inferior izquierdo de 25 mm en su diámetro mayor en el plano axial, de ubicación peribroncovascular, con pequeñas prolongaciones hacia la superficie pleural. Nódulo pulmonar sólido de bordes regulares, de 5 mm en segmento superior de lóbulo inferior izquierdo (imagen 167). No se observa derrame pleural. Superficies pleurales y pericardio sin lesiones. Corazón de tamaño normal. Grandes vasos mediastínicos son de trayecto y calibre conservado. Adenopatía hiliar izquierda de 12 mm. Linfonodos cervicales, axilares y mediastínicos de tamaño normal. No se observa lesiones óseas infiltrativas. Acuñamiento de cuerpos vertebrales T12, L1 y L2, con leve pérdida de alineamiento del muro posterior a nivel de L1 y fracturas no desplazadas de rasgo oblicuo en los cuerpos vertebrales lumbares superiores. Los cuerpos vertebrales dorsales medios presentan incipiente disminución de altura anterior, con esclerosis de las plataformas superiores.
Impresión: Opacidad focal del lóbulo inferior izquierdo que puede ser de origen inflamatorio o neoplásico. Indispensable controlar. Adenopatía hiliar izquierda. Acuñamiento de cuerpos vertebrales T12, L1 y L2 y alteración de la estructura de cuerpos vertebrales dorsales medios.